TC de tórax

Descripción de hallazgos:
Árbol traqueobronquial principal pero permeable. Patrón reticular periférico asociado a opacidades en vidrio esmerilado de predominio basal y pequeñas áreas de panal localizadas en segmento anterior de ambos lóbulos superiores, con algunas bronquiectasias bibasales. No se observan imágenes de condensación. Pequeño nódulo sólido de 3 mm en segmento superior del lóbulo inferior derecho (imagen 135). Nódulo de 13 mm lobulado y bien delimitado en el segmento posterior del lóbulo inferior derecho, que tiene al menos relación con una estructura venosa y que pudiera corresponder a una malformación vascular. Superficies pleurales y pericardio sin alteraciones. Grandes vasos mediastínicos de calibre y trayecto conservados. Algunas placas calcificadas en aorta y vasos coronarios. Corazón de tamaño normal. No se observan linfonodos mediastínicos ni hiliares aumentadas tamaño. No se observan lesiones óseas traumáticas ni destructivas. Elementos metálicos de sutura en cisura mayor derecha.

Impresión diagnóstica:
Enfermedad intersticial difusa con elementos de fibrosis, que corresponde a NSIP según antecedentes previos. Nódulo pulmonar basal derecho indeterminado, pudiera corresponder a un nódulo parenquimatoso o malformación vascular. Se sugiere considerar evaluar con Angiotac. Ateromatosis cálcica aortocoronaria.